TC de tórax
Hallazgos: La aorta torácica presenta leve dilatación focal inmediatamente distal al istmo, donde alcanza un calibre de 34 mm por un corto segmento. Numerosas placas ateromatosas hipodensas, parcialmente calcificadas, con algunas de ellas de superficie irregular en segmento torácico descendente, donde se identifica una pequeña placa de aspecto ulcerado, no asociada a cambios inflamatorios periaórticos. No se identifican flap de disección, hematomas ni estenosis significativas en el segmento torácico. Raíz aórtica y restantes segmentos de la aorta torácica de calibre conservado. Las medidas aproximadas de la raíz y de la aorta torácica son: Anillo aórtico 27,5 mm, porción sinusal 38 mm, unión sino tubular 32 mm, aorta ascendente tubular 35 mm, arco proximal 32 mm, arco distal 27 mm, istmo 25 mm, aorta torácica descendente inmediatamente distal al istmo 34 mm y aorta torácica a nivel del diafragma de 28 mm. Troncos supraaórticos de configuración habitual, presentan leve cantidad placas ateromatosas mixtas, sin identificar estenosis significativa. Vasos coronarios con extensas placas calcificadas. En este estudio no dirigido se identifican placas calcificadas en el tercio proximal de la arteria CD, observándose de aspecto filiforme hacia distal. Tronco de la arteria pulmonar de 26 mm de diámetro. Corazón de tamaño normal. No se observan linfonodos mediastínicos mayores de 10 mm. Superficies pleurales y pericardio sin alteraciones. Árbol traqueo-bronquial principal permeable. Engrosamiento bronquial difuso. Pulmones sin imágenes de condensación ni nódulos sospechosos. Tenues opacidades centrolobulillares en base pulmonar izquierda asociado a engrosamiento bronquial, con el aspecto de un pequeño foco de bronquiolitis. Esqueleto torácico sin lesiones traumáticas ni destructivas evidentes, con cambios degenerativos multisegmentarios
Impresión diagnóstica: Extensa enfermedad ateromatosa aórtica mixta y de troncos supraaórticos, con placas de aspecto vulnerable en aorta descendente. Ateromatosis de vasos coronarios, con hallazgos descritos en coronaria derecha que de estimarse necesario considerar evaluar dirigidamente.